TC DE TÓRAX
HALLAZGOS: Examen técnicamente adecuado, con buena opacificación de la arteria pulmonar y sus ramas. No se observan defectos de llene en el árbol arterial pulmonar compatibles con trombos. Tronco de la arteria pulmonar de 29 mm de diámetro. Aumento del tamaño cardíaco, con relación VD/VI < 1. Calcificaciones en la válvula aórtica. Reflujo del medio de contraste a vena cava inferior y venas suprahepáticas. Aorta y vena cava superior de calibre conservados. Ateromatosis aórtica. Dilatación de la vena ácigos. No se observan linfonodos mediastínicos aumentados de tamaño. Engrosamiento pleuropulmonar apical bilateral. No se observa derrame pleural. Pericardio sin alteraciones. Árbol traqueo-bronquial principal permeable. No se observa imágenes de condensación ni nódulos sospechosos. Banda atelectásica basal izquierda. Fractura costal de aspecto reciente del 8° arco posterior derecho. Fractura costal antigua del 10° arco posterior derecho Bocio Vía biliar de calibre aumentado, sin un factor obstructivo evidente.
IMPRESIÓN DIAGNÓSTICA: Examen sin evidencias de tromboembolismo pulmonar. Aumento del tamaño cardiaco, con dilatación de la vena ácigos y reflujo del medio de contraste a vena cava inferior y venas suprahepáticas, sugerente insuficiencia cardíaca derecha. Valvulopatía aórtica. Ateromatosis aórtica. Fractura costal de aspecto reciente del 8° arco posterior derecho. Bocio Vía biliar de calibre aumentado, sin factor obstructivo evidente